Descripción de hallazgos:
Árbol traqueo-bronquial principal permeable. Leve enfisema centrolobulillar y quistes enfisematosos Opacidades pleuropulmonares apicales derechas. Opacidades en vidrio esmerilado en los segmentos basales del lóbulo inferior derecho, con opacidades reticulares subpleurales, con aisladas bronquiectasias por tracción y algunas calcificaciones pulmonares. Signos de atrapamiento aéreo a derecha en el segmento lateral del lóbulo medio y del lóbulo inferior del mismo lado. Pequeños nódulos pulmonares bilaterales que varían entre 3 y 5 mm, el mayor de ellos en el segmento basal posterior derecho, (imagen 269, serie 1) No se observa derrame pleural. Corazón prominente en las cavidades cardíacas izquierdas. No se observa derrame pericárdico. Leve dilatación del tronco de la arteria pulmonar, mide 32 mm en su eje transverso. Ateromatosis cálcica aórtica con extensión hacia los vasos supraaórticos y de las arterias coronarias No se observan linfonodos mediastínicos aumentados de tamaño. Fractura parcialmente consolidada del arco del quinto arco costal posterior derecho Esqueleto torácico sin evidencia de lesiones óseas destructivas. Tiroides aumentado de tamaño con nódulo hipodenso izquierdo, que mide 8 mm en su eje mayor.

Impresión:
Nódulos pulmonares bilaterales indeterminados. Retículo y vidrio esmerilado bibasal posterior inespecífico. Leve enfisema. Tronco de la arteria pulmonar aumentado de calibre. Ateromatosis cálcica aórtica, de los vasos supraaórticos y de las arterias coronarias. Nódulo tiroideo izquierdo. Fractura parcialmente consolidada en quinto arco costal posterior derecho.